Tomografía computada de tórax
Descripción de hallazgos: Se explora dirigidamente el territorio de la arteria pulmonar. Defectos de llene que comprometen arterias pulmonar derecha, lobares y segmentarias pulmonares ipsilaterales. Defectos de llene subsegmentarios en lóbulo inferior izquierdo. Arteria pulmonar de 35 mm, con relación Ao/APulm igual a 1. No se identifican áreas de condensación. Banda atelectásica subsegmentaria en ambos lóbulos inferiores. Leve mosaico de perfusión difuso. No hay evidencia de derrame pleural. Corazón de tamaño normal, sin evidencias de sobrecarga ventricular derecha. No hay evidencias de derrame pericárdico. Aorta de calibre normal, elongada, con pequeñas placasde ateroma en el cayado. No se identifican adenopatías en mediastino. Pared torácica sin lesiones. No se identifican lesiones óseas destructivas. Fracturas por insuficiencia en cuerpo vertebral de T11 y L1. Lesión hipodensa exofítica en el espesor cortical de ambos riñones de hasta 20 mm
Impresión: Tromboembolia pulmonar agudo en evolución. Dilatación del tronco de la arteria pulmonar.